Informe de TC de tórax
Descripción de hallazgos: Árbol traqueo-bronquial principal permeable. No se observan imágenes de condensación. Leve enfisema paraseptal y centrolobulillar en zonas apicales de ambos pulmones. Pequeño nódulo calcificado en LSD, benigno. Superficies pleurales y pericardio sin alteraciones. Corazón de tamaño normal. Escasas calcificaciones coronarias. Grandes vasos mediastínicos de trayecto y calibre normales. No se observan linfonodos mediastínicos aumentados de tamaño. Esqueleto torácico sin lesiones traumáticas ni infiltrativas evidentes. Pequeña hernia hiatal por deslizamiento.
Impresión: Examen sin evidencias de diseminación de enfermedad de base. Leve enfisema pulmonar.